TOMOGRAFÍA COMPUTADA DE TÓRAX

HALLAZGOS:
Artefacto de movimiento respiratorio, lo que limita la calidad del estudio. Vía aérea principal permeable. Focos de condensación y opacidades en vidrio esmerilado en el lóbulo superior derecho, de distribución peribroncovascular. Opacidades peribroncovasculares en los lóbulos inferiores, inespecíficas. Bandas atelectásicas basales bilaterales. No se observa derrame pleural ni pericárdico. Corazón de tamaño normal. Grandes vasos mediastínicos permeables y de calibre normal. No se observan linfonodos mayores de 10 mm. No se identifican lesiones óseas de aspecto agresivo.

IMPRESIÓN:
Ocupación del espacio aéreo en el lóbulo superior derecho compatible con neumonía, con patrón indeterminado para COVID-19.